Informe de TC de tórax
Hallazgos: Examen técnicamente adecuado, con buena opacificación de la arteria pulmonar y sus ramas. No se observan defectos de llene en el árbol arterial pulmonar compatibles con trombos. Tronco de la arteria pulmonar de 27 mm de diámetro. Cámaras cardiacas de tamaño conservado, con relación VD/VI < 1. Tenues calcificaciones en el plano valvular aórtico. Signos sugerentes de trombosis crónica de la vena yugular izquierda y vena innominada, con abundantes colaterales. Restantes grandes vasos mediastínicos permeables y de calibre normal. Leve ateromatosis aórtica y de troncos vasculares supraaórticos, con algunas calcificaciones en tronco arterioso braquiocefálico. No se observan linfonodos mediastínicos mayores de 10 mm. Superficies pleurales sin alteraciones. Mínima cantidad de líquido pericárdico. Árbol traqueo-bronquial principal permeable. Pulmones sin imágenes de condensación ni nódulos de aspecto sospechoso. Opacidad nodular subpleural basal derecha de 8 mm, inespecífica. Esqueleto torácico sin lesiones agresivas evidentes.
Impresión: Examen sin evidencias de tromboembolismo pulmonar. Signos de trombosis crónica de las vena yugular izquierda e innominada. Mínimo derrame pericárdico. Ateromatosis aórtica y de vasos supraaórticos.